Informe de TC de tórax
Hallazgos: Árbol traqueo bronquial y principal permeable. En el lóbulo superior derecho en su segmento apical se observa una masa de aspecto neoplásico de hasta 47 mm, que contacta levemente la pleura mediastínica adyacente, sin signos evidentes de invasión, sin embargo no se observa un claro plano de clivaje con la vena cava superior. Existe una adenopatía hiliar ipsi lateral de hasta 26 mm. Adenopatías en la cadena mamaria derecha y linfonodos parietales derechos levemente aumentados de tamaño. No se observan otros nódulos en el parénquima pulmonar ni tampoco focos de condensación. Derrame pleural laminar Grandes vasos mediastínicos de calibre y trayecto normales. Silueta cardiaca de tamaño normal. Sonda enteral esofágica sin signos de complicación. Cambios degenerativos de columna dorsal. Lesión lítica y esclerótica en la 7 costilla derecha. No se observan otros linfonodos mayores a 10 mm, linfonodos paracardiacos de hasta 9 mm.
Impresión diagnóstica: Masa de aspecto neoplásico apical derecha, asociada a adenopatía hiliar ipsilateral. Adenopatías paracardiaca, mamaria derecha y parietales derechas. Derrame pleural laminar derecho. Lesión lítica y eclerótica en la séptima costilla derecha sospechosa de un implante secundario.